Informe de TC de tórax

Hallazgos:
Árbol tráqueo-bronquial principal permeable. Grandes vasos mediastínicos de trayecto y calibre normal. Pulmones sin imágenes de condensación. Pequeños nódulos sólido de 4 mm en el LM. No hay otros nódulos mayores a 4 mm. No se observa derrame pleural. No se observa linfonodos mediastínicos aumentados de tamaño. Corazón de tamaño normal. Esqueleto óseo sin lesiones destructivas. Leve dilatación de vía biliar extrahepática, mide 8 mm, sin causa evidente.

Impresión diagnóstica:
Pequeños nódulos sólidos en LM, de aspecto indeterminado.